TC de tórax
Hallazgos: Tráquea y bronquios principales permeables. Parénquima pulmonar de volumen y arquitectura normal, presentando enfisema de carácter leve con predominio en lóbulos superiores. Leve dilatación de bronquios distales en la língula asociado a opacidades en árbol en brote y en pequeños focos periféricos de consolidación. Opacidades agrupadas en árbol en brote en los segmentos basales de ambos lóbulos inferiores. En el mediastino no observo adenopatías, el corazón y los grandes vasos son de calibre y trayecto normales. No hay derrame pleural ni pericárdico. No se advierte hallazgos significativos en las estructuras óseas.
Impresión: Bronquiolitis multifocal asociado a algunas bronquiectasias cilíndricas distales, sugiere una bronquiolitis infecciosa, y descartar infección por micobacteria atípica.